Hallazgos: Árbol tráqueo-bronquial principal permeable. Pulmones bien insuflados. Se observa tenues áreas de disminución de la atenuación pulmonar que sugiere cambios obstructivos de la vía aérea. Leve patrón reticular periférico asociado a aumento de densidad en vidrio esmerilado de predominio periférico. No se observan imágenes de condensación ni nódulos. No se observa derrame pleural. Grandes vasos mediastínicos de trayecto conservado. Leve dilatación del tronco de la arteria pulmonar, mide 31 mm. Corazón de tamaño normal. Pericardio sin alteraciones. No se observa linfonodos mediastínicos aumentados de tamaño.
Impresión diagnóstica: Hallazgos sugerentes de enfermedad pulmonar intersticial inicial. Signos obstructivos de la vía aérea distal. Leve aumento de calibre de la arteria pulmonar.